TC de tórax

Antecedentes:
Sepsis sin foco. Colecistitis?. Neumonía multilobar izquierda. Anemia de células falciformes. Se cuenta con examen de TC del 04-06-19 para comparar.

Descripción de hallazgos:
Examen limitado parcialmente por artefacto de movimiento. Vía aérea principal permeable, no se identifican tapones mucosos en tráquea y bronquios principales. Persisten de los extensos focos de condensación del lóbulo inferior izquierdo y de gran parte del lóbulo superior izquierdo, en este último presenta mayor expansión y leve disminución de las opacidades en vidrio esmerilado. Los otros focos de condensación periféricos en los segmentos basal posterior del lóbulo inferior derecho y en el segmento basal anterior, han aumentado de tamaño, donde además se ha agregado leve derrame pleural laminar. Disminución significativa del derrame pleural izquierdo, actualmente laminar. Pericardio fino, sin derrame. Cámaras cardíacas sin cambios. Grandes vasos mediastínicos de calibre normal. Tronco arteria pulmonar 28 mm. Linfonodos mediastínicos menores de 10 mm. Esqueleto torácico sin lesiones agresivas evidentes.

Impresión diagnóstica:
Persisten los extensos focos de condensación del campo pulmonar izquierdo. Leve aumento de tamaño de los focos de condensación del lóbulo inferior derecho, agregándose mínimo derrame pleural ipsilateral. Disminución significativa del derrame pleural izquierdo, actualmente laminar.